TC de tórax
Descripción de hallazgos: Adecuada opacificación de la arteria pulmonar y de sus ramas principales, identificando un trombo en la rama de la arteria pulmonar para lóbulo inferior derecho que se extiende hacia los segmentos basales, observando flujo distal sólo en el segmento superior. El segmento basal posterior también se ocluye previo a su bifurcación. Este trombo oclusivo determina dilatación vascular y se asocia a imágenes de condensación de base subpleural con áreas de vidrio esmerilado más central y engrosamiento de los septos. Las condensaciones basales derechas, a diferencia de las visibles en la base del pulmón izquierdo, muestran significativo menor realce. Imágenes de condensación en la base izquierda y otras en banda asociadas a engrosamiento de los septos. Leve derrame pleural derecho. No se aprecia derrame pleural izquierdo significativo. Corazón de tamaño conservado, con relación VD / VI menor de 1. Pericardio sin derrame. Tronco de la arteria pulmonar de 31 mm. Región sinusal y aorta torácica ascendente dilatada, mide hasta 43 mm en segmento ascendente distal. Extensas placas ateromatosas hipodensas parcialmente calcificadas en el arco y aorta descendente, con placas de aspecto irregular. Vasos supraaórticos elongados y con ateromatosis mixta. Vía aérea central principal permeable. Pequeños nódulos pulmonares peribronquiales sólidos y subsólidos, de predominio periférico y en LLSS menores de 5 mm. Linfonodos mediastínicos menores de 10mm. Esqueleto torácico sin lesiones agresivas.
Impresión: Tromboembolismo pulmonar del lóbulo inferior derecho de aspecto reciente y con imagen sugerente de infarto pulmonar. Leve dilatación del tronco de la arteria pulmonar. Opacidades nodulares peribronquiales, que pudieran ser de origen inflamatorio infeccioso. Imagen de condensación - atelectasias de la base pulmonar izquierda. Dilatación de la raíz y aorta ascendente. Severa ateromatosis mixta aórtica con algunas placas de aspecto vulnerable. Leve derrame pleural derecho.